TC de tórax
Hallazgos: Examen técnicamente adecuado, con buena opacificación de la arteria pulmonar y sus ramas. Defecto de llene central y que determina dilatación de la rama de la arteria pulmonar para el segmento basal posterior, con extensión hacia el segmento basal lateral, compatible con un trombo agudo. Tronco de la arteria pulmonar levemente dilatada, mide 33 mm. Cámaras cardiacas de tamaño conservado, con relación VD/VI <1. Calcificaciones en vasos coronarios. Aorta torácica de calibre conservado, con algunas placas mixtas en el arco y aorta descendente. Troncos supraaórticos de origen convencional, con placas ateromatosas mixtas. Se han agregado pequeñas adenopatías paratraqueales e hiliares derechas de alta 13 mm, posiblemente reactivas. Superficies pleurales sin alteraciones. Mínima cantidad de líquido pericárdico. Pulmones poco insuflados. Árbol traqueo bronquial principal permeable. Secreciones en bronquio fuente derecho y engrosamiento bronquial bilateral en relación a focos de condensación. Se han agregado focos de condensación peribronquial en lóbulo medio y en ambos lóbulos inferiores, así como imágenes de relleno alveolar en la língula inferior. También se observan numerosas pequeñas opacidades nodulares centrolobulillares prácticamente en todos los lóbulos, con algunas de configuración de árbol en brote, como por ejemplo en el segmento posterior del LSD, anterior del LSI, língula y lóbulo medio. En particular un foco de condensación basal derecho presenta algunas áreas centrales en vidrio esmerilado y discreta morfología en cuña. Vía venosa central con extremo distal en aurícula derecha.
Impresión: Tromboemboslismo pulmonar agudo, sin signos de sobrecarga ventricular derecha. Dilatación del tronco arterial pulmonar. Se han agregado numerosas focos de condensación y nódulos centrolobulillares multifocales, de aspecto infeccioso inflamatorio. Uno de los focos de condensación basal derecho, se sugiere controlar dado su morfología pudiendo corresponder a un infarto. Adenopatías paratraqueales e hiliares derechas, de aspecto reactivo. Ateromatosis artocoronaria y de vasos supraaórticos.